HALLAZGOS: Árbol traqueo- bronquial principal permeable. Pulmones sin imágenes de condensación. No se observa nódulos mayores de 5 mm. Mínimo enfisema paraseptal de los ápices. Superficies pleurales y pericardio sin alteraciones. Corazón de tamaño normal. Grandes vasos mediastínicos de calibre y trayecto normales. No se observan linfonodos mediastínicos mayores de 10 mm. Numerosos linfonodos axilares e infraclavicular bilaterales, de hasta 9 mm, no confluentes. Esqueleto torácico sin lesiones traumáticas ni infiltrativas.
IMPRESIÓN: Mínimo enfisema pulmonar. Numerosos linfonodos axilares e infraclaviculares, hallazgo inespecífico.